Tomografía computada de tórax

Hallazgos:
Árbol tráqueo-bronquial principal permeable. No observo imágenes de condensación. Áreas de parénquima con patrón en mosaico. Las opacidades reticulares y en vidrio esmerilado periféricas de predominio basal, asociado a bronquielectasias en los lóbulos inferiores y língula, persisten de similar cuantía a examen previo. No observo áreas de panalización. Nódulo sólido subpleural derecho en el semento medial del lóbulo medio, de 5 mm, sin cambios significativos. Otros múltiples nódulos pulmonares, algunos calcificados, menores a 3 mm, de aspecto inespecífico. No observo derrame pleural. Corazón de tamaño normal. Grandes vasos mediastínicos de trayecto y calibre normales. Calcificaciones parietales aorticas y de troncos supraaórticos. Linfonodos paratraqueales izquierdo y derecho de 10 mm de diámetro menor, sin variaciones respecto a estudio previo. Pequeña hernia hiatal. Cambios degenerativos de la columna de predominio dorsal.

Impresión:
Control de enfermedad pulmonar intersticial difusa, sin cambios significativos respecto a estudio previo. Nódulo subpleural derecho sin cambios.